TOMOGRAFÍA COMPUTADA DE TÓRAX

HALLAZGOS:
Traquea de calibre normal. Extensa colección hidroaerea que ocupa gran parte del hemitórax izquierdo de base pleural que colapsa el pulmon ipsilateral y desplaza el mediastino a derecha. Pulmón derecho bien expandido con focos de vidrio esmerilado dispersos. No hay imagen de TEP. Corazon , aorta sin alteraciones.

IMPRESIÓN DIAGNÓSTICA:
Extensa colección de hemitorax izquierdo de aspecto inflamatorio infeccioso que impresiona como primera posibilidad corresponder a un empiema pleural .